Descripción de hallazgos: Examen técnicamente adecuado, con buena opacificación de arteria pulmonar y sus ramas. No se observan defectos de llenado de la arteria compatibles con trombos. Tronco de la arteria pulmonar de calibre normal, mide 27 mm a nivel de la bifurcación. Restantes grandes vasos mediastínicos de calibre trayecto normales. Cámaras cardíacas de tamaño normal, sin desviación del septo y con una relación VD/VI menor a 1. No se observa derrame pleural ni pericárdico. Árbol traqueo-bronquial principal permeable. No se observan imágenes de condensación ni nódulos mayores de 5 mm. Opacidades en vidrio esmerilado bilaterales, de predominio periférico y basal, parcheadas, asociada a algunas bandas parenquimatosas en las mismas localizaciones. Linfonodos mediastínicos e hiliares izquierdos levemente aumentados de tamaño. Esqueleto torácico sin lesiones de aspecto agresivo. Leve espondilosis dorsal. Nódulo mamario derecho de 9 mm.
Impresión: Examen sin evidencia de tromboembolismo pulmonar. Hallazgos altamente sospechosos de neumonía por COVID-19. Nódulo mamario derecho.